Tomografía computada de tórax

Descripción de hallazgos:
Acentuado compromiso enfisematoso con compromiso predominante de los lóbulos superiores. El árbol tráqueo bronquial principal se observa permeable. Placas ateromatosas calcificadas en las paredes aórticas. No se observa linfonodos mediastínicos aumentados de tamaño. Pequeño nódulo de 5 mm. de diámetro en el lóbulo medio . Bandas atelectásicas subsegmentarias en ambos lóbulos inferiores y en el lóbulo medio.

Impresión diagnóstica:
Importante enfisema pulmonar bilateral. Pequeño nódulo pulmonar de naturaleza indeterminada en el lóbulo medio. Ateromatosis cálcica aórtica.